Descripción de hallazgos:
Árbol tráqueo-bronquial principal permeable. Grandes vasos mediastínicos de trayecto y calibre normal. En segmentos basales se identifican múltiples múltiples áreas en vidrio esmerilado en alternados con algunos focos de condensación. Importante engrosamiento peribroncovascular y septal, asociado a derrame pleural basal bilateral Persiste derrame loculado en tercio superior de pleura mediastínica bilateral, de menor tamaño que examen previo Bandas atelectásicas subsegmentarias bibasales. Engrosamiento pleural bilateral, compatible con secuelas de pleurodesis. Nódulo en vidrio esmerilado de 8 mm en el segmento apical del LSD. No se observa linfonodos mediastínicos aumentados de tamaño. Corazón de tamaño normal. Leve derrame pericárdico y edema del tejido celular subcutáneo

Impresión diagnóstica:
Signos de edema pulmonar. Nódulo pulmonar derecho de mayor tamaño que examen previo. Engrosamiento pleural bilateral compatible con pleurodesis Derrame loculado en pleura medistínica bilateral. Derrame pericárdico leve Edema del tejido celular subcutáneo.